Tomografía computada de tórax

Hallazgos:
Adecuada opacificación de la arteria pulmonar y sus ramas principales, no identificando defectos de llene categóricos compatibles con tromboembolismo pulmonar. Corazón de tamaño normal, con adecuada relación de las cámaras ventriculares. Calcificación del plano anular mitral y en vasos coronarios. Pericardio fino, sin derrame. Tronco de la arteria pulmonar dilatado, mide 38 mm. Tráquea y bronquios principales permeables. Tubo traqueal a 36 mm de la carina. Menor insuflación pulmonar respecto estudio previo. Aumento de densidad de las opacidades pulmonares bilaterales de ubicación predominante periférica y mayor engrosamiento septal, conservando similar extensión. Los focos de mayor tamaño se ubican en el lóbulo superior derecho y en el lóbulo inferior izquierdo. No se observa derrame pleural ni neumotórax. Linfonodos paratraqueales inferiores bilaterales y subcarinales de discreto menor tamaño. Algunos linfonodos hiliares derechos de hasta 10 mm, sin cambios. Placas ateromatosas calcificadas en aorta y vasos supraaórticos. Esqueleto torácico sin lesiones infiltrativas evidentes. Cambios degenerativos en columna dorsal. Fractura de la plataforma inferior de una vertebra lumbar alta, posiblemente degenerativa. Sonda enteral con extremo distal infradiafragmático. Sobre distensión vesicular, presenta un diámetro transverso de 51 mm y no asocia cambios edematosos del tejido adiposo perivesicular.

Impresión:
Estudio sin evidencia de tromboembolismo pulmonar. Aumento de densidad con similar extensión de las opacidades pulmonares bilaterales. Dilatación del tronco de la arteria pulmonar. Resto del estudio sin nuevos hallazgos.